Informe de TC de tórax

Hallazgos:
El árbol traqueo bronquial principal se observa permeable. Dos nódulos de 4 mm de diámetro en el lóbulo superior derecho. Nodulo de 5 mm en el lobulo inferior derecho. Dos nódulos de 4 mm en el lobulo inferior izquierdo. Banda densa de aspecto residual en el segmento anterior del lóbulo superior derecho y segmento medial del lóbulo medio. Cámaras cardíacas de tamaño normal. Las estructuras vasculares mediastínicas no presentan alteraciones. No se observa linfonodos mediastínicos aumentados de tamaño. No se observa derrame pericárdico. No se observa derrame pleural. Nódulo suprarrenal izquierdo de 15 mm de diámetro.

Impresión diagnóstica:
Nodulo suprarrenal izquierdo que se sugiere estudiar en forma dirigida